Informe de TC de tórax
Hallazgos: Adecuado contraste de arteria pulmonar y ramas segmentarias. No se observa defectos de llene sugerentes de trombos. El tronco de la arteria pulmonar mide 26 mm. Corazón de tamaño normal, con una relación ventrículo derecho - ventrículo izquierdo menor de 1. Aorta torácica permeable y de calibre normal. Linfonodos cervicales inferiores derechos de hasta 10 mm, linfonodos prevascular de 8 mm y paraaórtico derecho de 7 mm. Arbol traqueo bronquial principal permeable. Foco de condensación y atelectasia que compromete gran parte del lóbulo inferior derecho. Atelectasias subsegmentarias y focos de relleno alveolar periféricos en el lóbulo inferior izquierdo. Derrame pleural derecho con componente intracisural. No se observa neumotórax.
Impresión: Examen sin evidencias de tromboembolismo pulmonar. Foco de condensación del lóbulo inferior derecho. Pequeño foco de relleno alveolar del lóbulo inferior izquierdo. Moderado derrame pleural derecho.